Tomografía computada de tórax
Hallazgos: Vía aérea principal permeable, con abundantes secreciones en el lumen de la tráquea. Moderado enfisema pulmonar de predominio centrolobulillar. Atelectasia parcial del lóbulo inferior derecho y completa del lóbulo inferior izquierdo. Leve derrame pleural bilateral, algo mayor a derecha. Grandes vasos mediastínicos permeables y de calibre conservado. Placas de ateroma parcialmente calcificadas aórticas y en arterias coronarias. Corazón levemente aumentado de tamaño por crecimiento de las aurículas. Mínimo derrame pericárdico. No se identifica adenopatías mediastínicas. Reservorio en región pectoral izquierda con catéter con extremo distal en vena cava superior. Catéter yugular derecho con extremo distal también en vena cava superior. Sonda enteral avanzada a abdomen. Esqueleto torácico sin lesiones infiltrativas.
Impresión: Derrame pleural bilateral. Atelectasias bibasales, mayor a izquierda. Enfisema pulmonar. Ateromatosis aortocoronaria. Derrame pericárdico y cardiomegalia leves.